Tomografía computada de tórax

Hallazgos:
Árbol traqueo bronquial principal permeable. Mucosidades en tráquea inferior y bronquio principal derecho. Tubo traqueal a aproximadamente 32mm de la carina. Atelectasia casi completa del pulmón izquierdo, asociado a algunos focos de relleno alveolar pequeños periféricos. Atelectasia segmentaria basal del LID. No se observa derrame pleural. Neumotórax laminar derecho anteromedial. Superficies pleurales sin alteraciones. Tubos pleurales derecho e izquierdo en el quinto espacio intercostal cuyos extremos distales se encuentran en el espacio pleural posterior. Grandes vasos mediastínicos de trayecto y calibre conservados, el tronco de la arteria pulmonar mide 20 mm. Imagen hipodensa excéntrica en el lumen de la vena cava superior compatible con trombo. También hay dilatación y contenido hipodenso que ocupa completamente el lumen de la vena yugular interna izquierda. Cambios postquirúrgicos de reemplazo valvular aórtico y de aorta ascendente con tubo valvulado. Ha disminuido la inflamación de partes blandas periaórticas. También ha disminuido de tamaño la imagen sacular que se llena de medio de contraste, de ubicada detrás de la aorta ascendente, mide 13 x 44 mm, ha adquirido morfología aplanada y ha disminuido el efecto de masa que ejercía sobre las estructuras adyacentes. Catéter de ECMO a través de la vena cava inferior con extremo distal en la unión cavo atrial superior, permeable. Dos catéteres venosos derechos, ambos en la VCS. Corazón de tamaño aumentado, a expensas de dilatación ventricular izquierda. Focos hipodensos subendocardicos septoapical y en la pared lateral del tercio medio del VI, este último con extensión a músculo papilar inferior. Cambios de cirugía de revascularización miocárdica, con by-pass permeables. Leve cantidad de líquido pericárdico. No se observa colecciones líquidas mediastínicas. Colección pericardiaca izquierda de próximamente 36 x 31 mm en sus mayores dimensiones en el plano axial, espontáneamente hiperdensa, sin realce significativo para aspecto hemático. No se observa signos de sangrado activo mediastínico en esta exploración. Aumento de densidad del tejido adiposo mediastínico anterior, con algunas burbujas de gas, cambios de aspecto postquirúrgico. Tres tubos de drenaje mediastínicos subxifoideos. Electrodos epicárdicos. No se observa adenopatías. Dehiscencia de esternotomía en el primer alambre de sutura ubicado en el manubrio, de aproximadamente 10 mm de diástasis, con leve irregularidad las superficies óseas. Restantes alambres continuos. Imágenes hipodensas con informes esplénicas.

Impresión diagnóstica:
Colección hemática mediastínica paracardíaca izquierda, según lo descrito, sin signos de sangrado activo. Cambios post quirúrgicos mediastínicos. Atelectasia del pulmón izquierdo. Signos de trombosis parcial de vena cava superior y completa de vena yugular interna izquierda, de aspecto reciente. Dilatación secuelas isquémicas en VI. Disminución de tamaño de la colección retroaórtica, posiblemente seudoaneurisma. Imágenes compatibles con infartos esplénicos.